TC de tórax
Hallazgos: Tráquea y bronquios permeables. Algunos nódulos pulmonares presentan discreto menor tamaño que en el estudio anterior, con variaciones no mayores de 1- 2 mm. P.ej. un nódulo del lóbulo superior derecho que medía 8 mm, mide 6 mm en este control (imagen 114). Los nódulos de mayor tamaño ubicados en la región superior del lóbulo superior derecho y segmento superior del lóbulo inferior izquierdo no presentan cambios significativos en el eje máximo. No se observa aparición de otros nódulos ni focos de condensación. Superficies pleurales sin engrosamiento o derrame. Aorta torácica y arteria pulmonar de calibre conservado. Aterosclerosis aórtica y de arterias coronarias. Corazón de tamaño normal. Persisten las adenopatías hiliares derechas de leve menor tamaño p.ej. una de ellas adyacente a la arteria para el lóbulo superior que medía 23 mm, mide 20 mm de otra adyacente a la arteria para el lóbulo inferior derecho que medía 22 mm, mide 19 mm. La adenopatía adyacente al bronquio fuente derecho mide 10 mm y medía 12 mm. No se observan lesiones óseas destructivas o infiltrativas.
Impresión: Leve disminución de tamaño de algunos nódulos pulmonares. Leve disminución de tamaño de adenopatías hiliares derechas.